TOMOGRAFÍA COMPUTADA DE TÓRAX
HALLAZGOS: Árbol traqueo-bronquial principal permeable. Pequeños nódulos y opacidades nodulares subpleurales bilaterales sin cambios al comparar con el estudio anterior. No se observan nódulos sospechosos. En el lóbulo inferior izquierdo se observan algunas opacidades nodulares y peribronquiales en vidrio esmerilado parcialmente confluentes que no estaban presentes previamente. No se observa derrame pleural. Corazón de tamaño normal. Pericardio sin alteraciones. Grandes vasos mediastínicos permeables. Ateromatosis aórtica. No se observan linfonodos mediastínicos aumentados de tamaño. En el proceso espinoso de T7 se observa lesión radiolúcida, sin bordes escleróticos, de 12 mm, sin variaciones y de aspecto no agresivo. Cambios degenerativos multisegmentarios de la columna dorsolumbar.
IMPRESIÓN DIAGNÓSTICA: Examen sin evidencia de diseminación en el parénquima pulmonar de primario conocido. Focos de atenuación en vidrio esmerilado, no presentes en estudio previo, posiblemente inflamatorio. Ateromatosis aórtica.